INFORME DE TC DE TÓRAX

HALLAZGOS:
Árbol traqueo-bronquial principal permeable. No se observan otras imágenes de condensación. Pequeña irregularidad pleural apical derecha. No se obervan nodulos sospechosos No se observa derrame pleural. Corazón de tamaño normal. Pericardio sin alteraciones Grandes vasos mediastínicos de trayecto y calibre normales. No se observan linfonodos mediastínicos aumentados de tamaño. Esofago dilatado con contenido liquido y gas en su interior Esqueleto torácico sin lesiones traumáticas ni infiltrativas evidentes.

IMPRESIÓN:
Sin evidencias de diseminacion de patologia de base.